Informe de TC de tórax
Hallazgos: Árbol tráqueo-bronquial principal permeable. Grandes vasos mediastínicos de trayecto y calibre normal. Cateter con su extremo distal en vena cava superior. Se identifica al menos 11 nódulos pulmonares, tres de ellos con cavitación central, el mayor de aproximadamente 8 mm No se observa derrame pleural. No se observa linfonodos mediastínicos aumentados de tamaño. Corazón de tamaño normal.
Impresión: Nódulos pulmonares compatibles con metástasis.